Hallazgos: Examen técnicamente adecuado, con buena opacificación de la arteria pulmonar y sus ramas. No se observan defectos de llene en el árbol arterial pulmonar compatibles con trombos. Tronco de la arteria pulmonar de 25 mm de diámetro. Cámaras cardiacas de tamaño conservado, con relación VD/VI < 1. Calcificaciones coronarias. No se identifica derrame pericárdico. Grandes vasos mediastínicos de trayecto y calibre normales. Ateromatosis aórtica y de vasos supraaórticos. Catéter venoso yugular derecho con extremo distal en vena innominada derecha. Adenopatías prevasculares, paratraqueales inferiores y subcarinales de hasta 12 mm. No se identifica derrame pleural ni neumotórax. Árbol traqueo-bronquial principal permeable. Tubo endotraqueal con extremo distal a 50 mm de la carina. Pulmones adecuadamente insuflados. Múltiples opacidades en vidrio esmerilado y focos de condensación parcheados que comprometen todos los segmentos pulmonares, de distribución peribroncovascular y periférica. Esqueleto torácico sin lesiones traumáticas ni infiltrativas evidentes. Sonda enteral con extremo distal en cuerpo gástrico.
Impresión: Examen sin evidencias de tromboembolismo pulmonar. Hallazgos tomográficos altamente sugerentes de neumonía por COVID-19. Adenopatías mediastínicas. Ateromatosis aórtica, supraaórtica y coronaria.